Tomografía computada de tórax

Hallazgos:
Vía aérea principal permeable. No identifico nódulos sospechosos. Pequeños granulomas calcificados subpleurales de hasta 3 mm en segmento basal lateral derecho y apicoposterior izquierdo. Tenue opacidad bibasal con patron incipiente crazy paving, inespecifico. Correlacionar clinicamente. Sin focos de condensación. Enfisema paraseptal leve y trazas de enfisema centroacinar. No se identifica derrame pleural ni neumotórax. Corazón de tamaño normal, sin derrame pericárdico. Grandes vasos mediastínicos de trayecto y calibre normales. No se observan adenopatías mediastínicas. Fracturas de aspecto no reciente del los arcos anteriores de la 3ª a 6ª costillas derechas. Esqueleto torácico sin lesiones de aspecto agresivo.

Impresión:
Enfisema paraseptal leve y trazas enfisema centroacinar. Fracturas antiguas de la 3ª a 6ª costillas derechas.